TOMOGRAFÍA COMPUTADA DE TÓRAX
HALLAZGOS: Vía aérea principal permeable. Bronquiectasias cilíndricas en el LSI y LM asociadas a impactaciones mucosas hacia distal, sin cambios. Atelectasia parcial del lóbulo medio y del segmento ápico-posterior del lóbulo superior izquierdo, sin variaciones. No se observa imágenes de condensación ni nódulos sospechosos. No se aprecia derrame pleural ni pericárdico. Corazón de tamaño normal, con ateromatosis de vasos coronarios. Grandes vasos mediastínicos permeables, de calibre normal. El tronco de la arteria pulmonar mide 21 mm. Placas de ateroma parietales no calcificadas en aorta descendente y troncos supraaórticos. No se observa linfonodos mediastínicos aumentados de tamaño, con algunos No se identifica lesiones óseas de carácter destructivo. Reservorio subcutáneo pectoral derecho, con extremo distal de su catéter en vena cava superior.
IMPRESIÓN: Examen sin evidencia de diseminación torácica. Resto del estudio sin cambios significativos.